INFORME DE TC DE TÓRAX
DESCRIPCIÓN DE HALLAZGOS: Árbol traqueo-bronquial principal permeable. Nódulo sólido de 5 mm en el segmento basal lateral del LII (imagen 149), sin cambios. Tres nódulos sólidos adyacentes, de hasta 6 mm, en el segmento posterior del lóbulo superior derecho (imágenes 96, 99 y 100), de similares características, parcialmente identificables en el estudio previo. Pequeños nódulos calcificados, de hasta 2 mm, distribuidos al azar, de aspecto benigno. Nódulo poligonal pericisural en el segmento posterior del lóbulo superior derecho, con aspecto de linfonodo, sin cambios. Quiste de 16 mm en el segmento basal anterior del LID, sin cambios. No se observan imágenes de condensación. Ya no se identifican las opacidades en vidrio esmerilado vistas en el estudio previo. Atelectasias subsegmentarias en el lóbulo medio. No se observa derrame pleural ni neumotórax. El reto del estudio no muestra cambios significativos.
IMPRESIÓN: Control de nódulo pulmonar izquierdo, sin cambios, indeterminado. Nódulos pulmonares derechos, indeterminados. Quiste pulmonar en LID, sin cambios.